Tomografía computada de tórax
Hallazgos: Árbol traqueo-bronquial principal permeable. Atelectasias bibasales subsegmentarias. No se identifica imágenes de condensación ni nódulos sospechosos. Superficies pleurales y pericardio sin alteraciones. Corazón de tamaño normal. Grandes vasos mediastínicos de trayecto y calibre normales. No se observa linfonodos mediastínicos aumentados de tamaño. Hernia hiatal con ascenso del fondo gástrico a mediastino posterior, ocupando el tercio inferomedial del hemitórax izquierdo. Clips quirúrgicos en estomago y hemidiafragma izquierdo. No se identifica aumento de atenuación del tejido adiposo mediastínico adyacente ni colecciones. Esqueleto óseo visible sin lesiones traumáticas ni destructivas evidentes. Cambios degenerativos glenohumerales derechos.
Impresión: Hernia hiatal con ascenso del fondo gástrico a mediastino posterior.